Tomografía computada de tórax

Hallazgos:
Se obtuvo adecuada representación tanto en el territorio arterial, pulmonar como sistémico. La raíz aórtica exhibe calibre normal, hay una moderada dilatación de la aorta ascendente hasta 4.1 cm y existe una deformación en su tercio más cefálico en que se observa la aorta adosada al tronco de la arteria pulmonar, existiendo un plano de clivaje hipodenso con algunas calcificaciones entre ambas estructuras que impresiona corresponder a los cambios post quirúrgicos conocidos, no se advierte áreas de comunicación interlumen ni paso de medio de contraste entre la aorta y la arteria pulmonar. El arco aórtico es de calibre normal. Ligamento arterioso calcificado, no se observa ductus permeable. Aorta descendente de calibre normal. El tronco de la arteria pulmonar se ve severamente dilatado, alcanzando un calibre de 5.3 cm, ambas ramas principales se observan moderadamente dilatadas. Las ramas intrapulmonares se ven permeables, evaluables hasta el nivel segmentario, no se observa imágenes de tromboembolismo. Las venas pulmonares drenan normalmente hacia la aurícula izquierda. El corazón presenta severa dilatación de las cavidades derechas, de modo que el ventrículo derecho alcanza un diámetro transverso de 5.4 cm, y presenta engrosamiento difuso de sus paredes hasta 5 mm y engrosamiento de las estructuras musculares intraventriculares. La válvula tricúspide presenta severa dilatación de su anillo, que alcanza 4.9 cm. La aurícula derecha se ve dilatada en forma severa, alcanzando un diámetro transverso de 10 cm y antero posterior de 6 cm. Aurícula y ventrículo izquierdos de calibre normal. En fase tardia no se observa trombos intracavitarios. Vena cava inferior severamente dilatada con presencia de reflujo del medio de contraste hacia las venas hepáticas. No observo hipertrofia de la las arterias bronquiales. No observo derrame pleural ni pericárdico. A nivel del parénquima pulmonar se observa algunos tractos densos inespecífico en el segmento lateral del lóbulo medio y lingular inferior. No se observa derrame pleural.

Impresión:
Control de ventana aorto pulmonar operada, sin evidencias a este metodo de estudio de comunicación interlumen actual. Signos de hipertensión pulmonar severa. No observo signos de tromboembolismo pulmonar. Severa dilatación de las cavidades cardiacas derechas. Hipertrofia de la pared del ventrículo derecho.